TC de tórax
Descripción de hallazgos: Ascenso gástrico hacia el mediastino derecho, anastomosis amplia, no se observa filtración del medio de contraste administrado por vía enteral. Árbol traqueo-bronquial principal permeable. No se aprecia neumomediastino. Parénquima pulmonar sin imágenes de condensación ni nódulos sospechosos. No se observa derrame pleural ni neumotórax. Corazón de tamaño normal. Calcificaciones coronarias. Grandes vasos mediastínicos de trayecto y calibre conservado, permeables. No se identifica adenopatías mediastínicas ni colecciones. Sonda enteral avanzada a abdomen. Enfisema de partes blandas toracoabdominal derecho. Fractura del noveno arco costal lateral derecho, sin desplazamiento significativo de los segmentos óseos. Tornillo en cabeza humeral derecha. Disminución de los cambios inflamatorios de las partes blandas del hipocondrio derecho, en relación a sitio de entrada del trocar.
Impresión diagnóstica: Sin evidencias de filtración. Ateromatosis coronaria. Fractura costal derecha.